HALLAZGOS:
Árbol traqueo-bronquial principal permeable. Tubo endotraqueal a 37 mm de la carina. Leve engrosamiento septal liso asociado a tenues opacidades en vidrio esmerilado biapicales, de predominio a izquierda. Atelectasias subsegmentarias de lóbulos inferiores y lingular. No se observa imágenes de condensación ni nódulos sospechosos evidentes. Derrame pleural bilateral de leve cuantía. Leve dilatación biauricular. No se observa derrame pericárdico. Calcificaciones coronarias y del plano valvular aórtico. Grandes vasos mediastínicos de calibre normal. Aorta elongada, con calcificaciones parietales. Catéter venoso yugular derecho con extremo distal en el tronco braquiocefálico derecho. Otro catéter venoso subclavio derecho con extremo distal en aurícula derecha. No se observan linfonodos mediastínicos ni axilares aumentados de tamaño. Sonda enteral con extremo distal en cuerpo gástrico. Esqueleto torácico sin lesiones de aspecto agresivo.

IMPRESIÓN:
Signos de congestión intersticial asociados a leve derrame pleural bilateral. Resto sin cambios significativos que consignar.